TC DE TÓRAX
HALLAZGOS: Árbol traqueo-bronquial principal permeable. Pulmones sin imágenes de condensación ni nódulos sospechosos. Atelectasias subsegmentarias bibasales. Enfisema paraseptal sustancial bilateral y centrolobulillar leve. Líquido pleural laminar bilateral. Aumento en el número y tamaño de los nódulos con densidad de partes blandas extrapleurales posteriores derechos, el mayor de ellos mide 20 mm de espesor (previamente 13 mm). Aparición de un nódulo extrapleural entre el 1er y 2do arcos costales posteriores derecho, de 23 mm, el cual se proyecta a la región pulmonar adyacente a un enfisema paraseptal y otro en la cadena mamaria interna derecha superior de 18 mm. Corazón de tamaño normal. Nódulo sólido de 21 mm en el pericardio, contactando la superficie miocárdica del ápex, no visualizado en estudio previo, con otro pequeño nódulo satélite. Grandes vasos mediastínicos de trayecto y calibre normales. No se observan linfonodos mediastínicos ni axilares aumentados de tamaño. Cambios degenerativos de la columna dorsal. Ginecomastia bilateral. En las porciones superiores del abdomen se visualizan múltiples masas retroperitoneales, sin cambios significativos respecto a estudio dirigido reciente.
IMPRESIÓN: Aumento en el número y tamaño de los nódulos sólidos extrapleurales derechos y aparición de un nódulo pericárdico. Resto del examen sin cambios significativos.